Descripción de hallazgos:
Aorta torácica permeable, sin flap de disección ni hematoma intramural, tampoco trombos ni cambios inflamatorios perivasculares, con dilatación fusiforme de la porción descendente a nivel diafragmático, con una extensión de 80 mm y un diámetro máximo de 45 x 46 mm, cuyo límite inferior coincide con el origen de las arterias renales. Finas placas ateromatosas parietales parcialmente calcificadas parietales aórticas. Troncos supraaórticos y arterias coronarias permeables en el origen, con algunas placas ateromatosas no significativas en los troncos. Medidas de la aorta: Segmento Medida (mm) Anillo valvular aórtico 27 x 30 Porción sinusal 40 x 41 x 41 Unión sino-tubular 34 x 37 Aorta ascendente proximal 36 Aorta ascendente distal 36 Arco aórtico transverso 29 Arco aórtico distal 28 Istmo 26 Tronco de la arteria pulmonar de 31mm de diámetro, con una relación arteria pulmonar / aorta menor a 1. Corazón de tamaño normal. Calcificaciones extensas de arterias coronarias. No se observa derrame pleural. Cambios postquirúrgicos de lobectomía superior derecha. Resto del árbol traqueo-bronquial principal permeable. Engrosamiento bronquial difuso. Pulmones sin imágenes de condensación ni nódulos sospechosos. Escaso vidrio esmerilado y bandas parenquimatosas subpleural basal posterior derecho, sin panalización, con aisladas bronquiolectasias por tracción. Nódulos centrolobulillares en vidrio esmerilado en el segmento basal medial del lóbulo inferior derecho, con disposición de "árbol en brote". Múltiples nódulos calcificados difusos, beningos. Moderado enfisema centrilobulillar y paraseptal sustancial. No se observa linfonodos mediastínicos ni hiliares aumentados de tamaño. No se observa lesiones traumáticas ni destructivas del esqueleto torácico. Leve espondilosis dorsal y fusión parcial de cuerpos vertebrales cervicales inferiores.

Impresión:
Aneurisma fusiforme de la aorta descendente toracoabdominal, con las características descritas. Ateromatosis aortocoronaria y de los vasos supraaórticos. Signos de bronquiolitis infecciosa en lóbulo inferior derecho. Enfisema pulmonar.